Tomografía computada de tórax

Descripción de hallazgos:
Tráquea y bronquios principales permeables. No se observa imágenes de condensación. Estabilidad de la cicatriz pulmonar del vértice izquierdo, con material de sutura in situ. No se aprecia cambios significativos en cuanto a tamaño y morfología de los nódulos conocidos que se controlan. Se ubican todos en el lóbulo inferior derecho en los segmentos basal lateral (imagen 243) de 5 mm , basal anterior (imagen 218) de 8 mm, superior (imagen 184) de 3mm, este ultimo subsólido. No han aparecido nuevas lesiones nodulares de aspecto sospechosos. Enfisema pulmonar paraseptal y centrolobulillar moderado, con bulas subpleurales en lóbulos superiores, sin cambios. Superficies pleurales sin alteraciones. No se observa derrame pleural. Corazón de tamaño normal. Pericardio sin alteraciones. Stent en arteria CD. Grandes vasos mediastínicos de trayecto y calibre normales. Ateromatosis cálcica aórtica. No se observa linfonodos mediastínicos aumentados de tamaño. Esqueleto torácico sin lesiones traumáticas ni infiltrativas evidentes. Reservorio de quimioterapia en región pectoral derecha, con extremo distal en vena cava superior.

Impresión diagnóstica:
Nódulos pulmonares derechos, estables. Enfisema pulmonar. Ateromatosis aórtica.